Hallazgos: Tráquea y bronquios principales permeables. Pulmones adecuadamente ventilados, sin focos de condensación. Se observa un engrosamiento nodular focal de 5 mm de la pleura apical derecha, ya presente en estudio previo (imagen 69). Pequeño broncocele del segmento apical derecho, con una imagen nodular adyacente de aspecto vascular (imagen 74). No se observa derrame pleural ni pericárdico. Abundantes linfonodos mediastínicos, menores de 10 mm. Corazón presenta calcificaciones y cambios secundarios a plastía mitral. Aumento de tamaño de la aurícula izquierda, mide aproximadamente 88 x 74 x 71 mm en eje tres cámaras. Hipodensidad persistente en extremo distal de la orejuela izquierda sospechoso de un trombo Dilatación de aorta ascendente, mide 46 mm. El cayado mide 33 mm y la aorta descendente 30 mm. De las calcificaciones aórticas y en el cayado y aorta descendente. En la aorta ascendente no se observan placas de calcio. Arterias coronarias con placas de ateroma, sin signos de estenosis mayor de 50%. Dilatación de la arteria pulmonar, mide 33 mm. Hernia hiatal con ascenso del fondo gástrico. Esqueleto torácico sin alteraciones traumáticas ni destructivas. Suturas metálicas de esternotomía media, continuas. Bocio de aspecto multinodular.
Impresión diagnóstica: Cardiomegalia a expensas de la aurícula izquierda. Trombo distal en la orejuela izquierda. Aumento de calibre de la arteria pulmonar. Dilatación de aorta ascendente.